Informe de TC de tórax
Hallazgos: Examen técnicamente limitado. Catéter venoso central subclavio derecho con extremo distal en aurícula derecha. Tráquea y bronquios primarios permeables. Bronquios basales parcialmente visibles, probablemente por impactaciones mucosas y compresión extrínseca. Engrosamiento de paredes bronquiales tanto axiales como periféricas. Foco de condensación lingular, con broncograma aéreo en su interior, asociado a aéreas de vidrio esmerilado. Atelectasia-condensación del lóbulo inferior derecho y algunos segmentos del lóbulo inferior izquierdo, acompañadas de algunas opacidades en vidrio esmerilado en parénquima adyacente. Moderado derrame pleural bilateral, sin signos de tabicación. Grandes vasos mediastínicos de trayecto normal. Dilatación sacular de la zona inferior del arco aórtico, con diámetro de hasta 3,4 cm.. Corazón aumentado de tamaño a expensas de las cuatro cavidades cardiacas. Leve derrame pericárdico. Extensas placas ateromatosas calcificadas en aorta, coronarias y vasos supraaórticos. No se observan linfonodos aumentados de tamaño. Fractura por aplastamiento del cuerpo vertebral T12. Cambios degenerativos de columna dorsal. Leve dilatación esofágica proximal. Aumento de tamaño de aspecto nodular de glándula tiroides. En cortes visibles de abdomen se observa masa renal izquierda.
Impresión: Foco de condensación lingular y opacidades en vidrio esmerilado sugieren compromiso inflamatorio infeccioso sobreagregado a su cardiopatia basal. Cardiomegalia global. Moderado derrame pleural bilateral. Atelectasia en los lóbulos inferiores asociado al derrame. Aterosclerosis aórtica y coronaria. Dilatación sacular en el cayado aórtico.